Tomografía computada de tórax

Antecedentes clínicos. Control intubación vía aérea. Estudio limitado parcialmente por hipoinsuflación. Hallazgos Tubo traqueal a 25 mm de la carina. Vía aérea central principal permeable. Imágenes de condensación atelectasia en segmentos basales de ambos lóbulos inferiores. Nódulo subpleural en lóbulo superior derecho de 4 mm, inespecífico. Corazón aumentado de tamaño, con marcada dilatación de cavidades izquierdas. Extensas calcificaciones en vasos coronarios y algunas en el plano valvular aórtico. Dilatación de la aorta ascendente, que mide de 42 mm. Calcificaciones parietales aórticas. Tronco de la arteria pulmonar de calibre de conservado, mide 29 mm. No identifico linfonodos mediastínicos mayores de 10 mm. Pericardio fino, sin derrame. Mínimo derrame pleural bilateral. Aumento de atenuación y leve enfisema en las partes blandas de la región supraclavicular izquierda, que puede estar en contexto de instalación de vía venosa. Esqueleto torácico sin lesiones agresivas evidentes. Signos de daño hepático crónico, esplenomegalia y estructuras vasculares dilatadas en hilio esplénico y renal que pueden corresponder a shunts.

Impresión:
Imágenes de condensación - atelectasia en ambos lóbulos inferiores. Derrame pleural laminar bilateral. Cardiomegalia con signos de crecimiento de cavidades izquierdas. Leve dilatación de aorta ascendente y ateromatosis aortocoronaria. Daño hepático crónico con signos de hipertensión portal.